Antecedentes clínicos: Neurofibromatosis.
Descripción de hallazgos: Vía aérea principal permeable. No se observa imágenes de condensación ni nódulos pulmonares sospechosos. Superficies pleurales y pericardio sin alteraciones. Corazón de tamaño normal. Grandes vasos mediastínicos de calibre y trayecto conservados. No se observa masas mediastínicas. No se identifica linfonodos mediastínicos aumentado de tamaño. No se observa lesiones óseas infiltrativas ni destructivas.
Impresión: Examen sin hallazgos de significado patológico.